TOMOGRAFÍA COMPUTADA DE TÓRAX
HALLAZGOS: Árbol traqueo-bronquial principal permeable. Bronquio traqueal para el segmento apical del LSD conocido. Pulmones sin imágenes de condensación. Persisten sin variaciones los pequeños nódulos centrolobulillares en vidrio esmerilado de hasta 4 mm en segmento basal posterior del LID (imágenes 249 y 264). Disminución de las opacidades en vidrio esmerilado lingulares inespecíficas descritas previamente. Bronquiectasias quísticas del LID sin cambios. Superficies pleurales y pericárdica sin alteraciones. Corazón de tamaño normal. Grandes vasos mediastínicos de trayecto y calibre normales. No se observa linfonodos mediastínicos aumentados de tamaño. Esqueleto torácico sin lesiones infiltrativas ni destructivas evidentes. Pequeños nódulos tiroideos hipodensos bilaterales, sin cambios. Reservorio de quimioterapia en región pectoral derecha, con catéter cuyo extremo distal se ubica en vena cava superior.
IMPRESIÓN: Menor representación de las opacidades en vidrio esmerilado lingulares, inespecíficas. Resto del examen sin variaciones significativas y sin evidencia de diseminación en el tórax.